TOMOGRAFÍA COMPUTADA DE TÓRAX
HALLAZGOS: Vía aérea principal permeable. Moderado enfisema pulmonar de predominio centrolobulillar y leve enfisema paraseptal, mayor que en estudio previo. Retículo, bronquiectasias y bronquiolectasias por tracción bilaterales tanto periféricos y como peribroncovascular y panalización en el lóbulo inferior derecho, que no estaban presentes en examen previo. Atelectasia redonda en el lóbulo medio y otra más pequeña del lóbulo inferior derecho, sin variaciones. Focos de relleno alveolar y vidrio esmerilado parcheados periféricos y peribroncovasculares en el pulmón izquierdo, fundamentalmente en el lóbulo superior y otros periféricos en el lóbulo superior derecho. Derrame pleural bilateral leve, mayor a izquierda. Nódulos tiroideos hipodensos bilaterales. Dilatación de la aorta ascendente, mide 43 mm. El tronco arterial pulmonar también está dilatado, mide 33 mm. Placas de ateroma calcificadas parietales aórticas. Corazón aumentado de tamaño. Leve cantidad líquido pericárdico. Linfonodos mediastínicos paratraqueales superiores derechos, prevasculares y paratraqueales inferiores bilaterales levemente aumentados de tamaño hasta 11 mm. Marcapasos pectoral izquierdo, con extremos electrodos en orejuela derecha, tercio apical de la pared lateral del VD y en VI a través del seno coronario. Sin lesiones óseas de carácter agresivo. El hígado tiene densidad normal.
IMPRESIÓN: Enfisema y signos de fibrosis pulmonar. Relleno alveolar y vidrio esmerilado bilateral, de predominio en lóbulo superior izquierdo, que puede ser de origen inflamatorio o neoplásico. Atelectasias redonda derechas, sin cambios. Derrame pleural bilateral leve mayor a izquierda. Cardiomegalia. Dilatación de aorta ascendente y de arteria pulmonar. Pequeñas adenopatías mediastínicas. Nódulos tiroideos.